INFORME DE TC DE TÓRAX

HALLAZGOS:
Examen técnicamente adecuado, con buena opacificación de la arteria pulmonar y sus ramas. No se observan defectos de llene en el árbol arterial pulmonar compatibles con trombos. Tronco de la arteria pulmonar de 27 mm de diámetro. Cámaras cardiacas de tamaño conservado, con relación VD/VI < 1. Grandes vasos mediastínicos sin alteraciones. Mayor representación de linfonodos mediastínicos e hiliares, ninguno mayor a 10 mm en su eje menor. Superficies pleurales y pericardio sin alteraciones. Árbol traqueo-bronquial principal permeable. Leve engrosamiento de la pared de ambos bronquios fuentes. Banda atelectásica sunsegmentaria en el lóbulo inferior derecho. Tenues opacidades en vidrio esmerilado en segmento apical del lóbulo superior derecho, ambos lóbulos inferiores y lóbulo medio. Quiste de 6 mm en el segmento anterior del lóbulo superior derecho. No se observan nódulos mayores o iguales a 5 mm en el parénquima pulmonar Esófago torácico levemente dilatado, con abundante contenido líquido. Esqueleto torácico sin lesiones. Nódulo tiroideo derecho de aproximadamente 15 mm, el cual puede caracterizarse de mejor manera con ultrasonido. Vesícula biliar normalmente distendida, con un cálculo calcificado en su interior. Quiste simple hepático de 13 mm en el segmento III.

IMPRESIÓN:
Examen sin evidencias de tromboembolismo pulmonar. Opacidades en vidrio esmerilado en ambos campos pulmonares, que pueden estar en contexto inflamatorio-infeccioso. Colelitiasis. Quiste simple hepático.